Descripción de hallazgos: Árbol traqueo-bronquial principal permeable. Opacidades reticulares periféricas en ambos campos pulmonares, sin un claro gradiente craneocaudal, algunas asociadas a tenues focos de vidrio esmerilado y bronquiectasias por tracción, de similar extensión respecto a estudio previo. No se observan focos de condensación ni panalización. Enfisema paraseptal leve y centrolobulillar en traza, sin cambios. Nódulos sólidos de hasta 6 mm segmento apicoposterior (imagen 78, 71) y en segmento anterior izquierdos y en segmento apical del lóbulo superior derecho (imagen 68), sin variación. Nódulos sólidos periféricos de 4 mm en segmento anterior del lóbulo superior derecho (imagen 131) y otro de 4 mm en segmento medial de lóbulo medio y (imagen 145), con aspecto de linfonodos intrapulmonares. No se observan derrame pleural. Corazón de tamaño normal. Algunas placas ateroma calcificadas en el arco aórtico y en tronco braquiocefálico. Linfonodos mediastínicos normales. Pequeña hernia hiatal, sin cambios. Esqueleto torácico sin lesiones destructivas.
Impresión diagnóstica: Hallazgos compatibles con enfermedad intersticial pulmonar difusa fibrosante, con patrón de probable UIP, de similar extensión respecto a estudio previo. Estabilidad de los nódulos pulmonares de aspecto indeterminado. Enfisema pulmonar, sin cambios. Ateromatosis cálcica aórtica y de tronco braquiocefálico.